Tomografía computada de tórax

Descripción de hallazgos:
Se logra adecuado contraste a nivel de arteria pulmonar y ramas segmentarias. No se observan defectos de llene sugerentes de trombos. Arteria pulmonar a nivel de la bifurcación de calibre normal, mide 22 mm. Cámaras cardiacas de tamaño normal, sin desviación de septo y con relación VD/VI menor a 1. Árbol tráqueo-bronquial principal permeable. Grandes vasos mediastínicos de trayecto y calibre normal. Pulmones bien insuflados, sin imágenes de condensación ni nódulos. No se observa linfonodos mediastínicos aumentados de tamaño. Múltiples lesiones líticas vertebrales y esternales. Nodulo de partes blandas de 14 mm de diámetro mayor, para vertebral derecha a nivel de D7.

Impresión diagnóstica:
Examen negativo para tromboembolismo pulmonar. Lesiones líticas vertebrales y esternales compatibles con diagnóstico de referencia. Nodulo paravertebral derecho